Tomografía computada de tórax

Hallazgos:
Cánula de traqueostomía bien posicionada. Engrosamiento de la pared de la tráquea y los bronquios principales, que predomina en las paredes lateral y anterior, con respeto relativo de la pared posterior, de similar característica con respecto al estudio previo. El lumen de la tráquea mide aproximadamente 8 mm, y existe una aparente disminución del calibre en espiración (cortes de la tráquea distal realizado durante espiración espontánea) donde el calibre anteroposterior disminuye a 4 mm. Estenosis de ambos bronquios principales, que no ha variado respecto a lo descrito en estudio previo. Los bronquios lobares y segmentarios presentan calibre normal. Impactación mucosa en bronquio basal posterior del lóbulo inferior izquierdo, con algunas opacidades en árbol en brote hacia distal. Múltiples nódulos pulmonares calcificados en el lóbulo inferior izquierdo. Aorta y arteria pulmonar de calibre normal, corazón de tamaño conservado. No hay derrame pleural ni pericárdico. Resto sin variación.

Impresión:
Estenosis de la tráquea y de los bronquios principales con engrosamiento de la pared, y signos de disminución significativa del calibre en espiración, sin variaciones significativas con respecto al estudio previo. Granulomas calcificados en lóbulo inferior izquierdo.